Informe de TC de tórax
Descripción de hallazgos: Se compara los nódulos de los siguientes segmentos: · Apical del lóbulo superior derecho: 30 mm. (sin cambios). · Anterior del lóbulo superior derecho: 34 x 20 (37 x 23). Este nódulo actualmente se encuentra cavitado. · Língula: 21 mm. (21 mm.). · Anteromedial del lóbulo inferior izquierdo: 8 mm. (10 mm.). · Posterior del lóbulo inferior izquierdo: 8 mm. (12 mm.). Extenso enfisema pulmonar centro lobulillar y paraseptal con bulas. No se observa derrame pleural. Grandes vasos de trayecto y calibre conservado. No se observa adenopatías mediastínicas o hiliares. Hipertrofia del arterias bronquiales.
Impresión diagnóstica: Leve disminución de tamaño de los nódulos en control. Cavitación del nódulo de mayor tamaño en el lóbulo superior derecho.